Descripción de hallazgos: Examen técnicamente adecuado, con buena opacificación de la arteria pulmonar y sus ramas. No se observan defectos de llene en el árbol arterial pulmonar compatibles con trombos. Tronco de la arteria pulmonar de 26 mm de diámetro. Cámaras cardiacas de tamaño conservado, con relación VD/VI < 1. No se identifica derrame pericárdico. Grandes vasos mediastínicos de calibre y trayecto conservados. No se observan linfonodos mediastínicos aumentados de tamaño. Derrame pleural laminar izquierdo y cisural derecho. Árbol traqueo-bronquial principal permeable. Opacidades atelectásicas en ambas bases pulmonares. Nódulo pulmonar de 4 mm en lóbulo medio (imagen 151) Esqueleto torácico sin lesiones traumáticas ni infiltrativas evidentes.
Impresión: Examen sin evidencias de tromboembolismo pulmonar. Opacidades atelectásicas en ambas bases pulmonares. Derrame pleural bilateral leve. Nódulo pulmonar en lóbulo medio, de naturaleza indeterminada.